INFORME DE TC DE TÓRAX
HALLAZGOS: Artefacto por movimiento respiratorio y cardíaco, que degrada la calidad de la imagen. Adecuado contraste de la arteria pulmonar y sus ramas principales. No se observa defectos de llene sugerentes de trombos. El tronco arterial pulmonar es de calibre normal, mide 22 mm. Corazón de tamaño conservado, con una relación VD/VI menor de 1. Leve cantidad de líquido pericárdico. Aorta torácica de calibre normal, permeable. Linfonodos mediastínicos de tamaño normal. No se observa adenopatías axilares. Vía aérea principal permeable. No se observa focos de condensación. Atelectasias subsegmentarias basales izquierdas. Leve engrosamiento del intersticio axial y de algunos septos. No se observa nódulos pulmonares sospechosos. Derrame pleural laminar izquierdo. Esqueleto torácico sin lesiones destructivas.
IMPRESIÓN: Sin evidencias de tromboembolismo pulmonar. Leve patrón intersticial pulmonar bilateral sugerente de edema. Derrame pleural laminar izquierdo.